TC de tórax

Hallazgos:
Árbol traqueobronquial principal permeable. Derrame pleural derecho de menor cuantía que en examen previo, sin signos de tabicación. Derrame pleural laminar a izquierda, con tubo de drenaje percutáneo multipropósito en la cavidad pleural. Atelectasias pasivas de las porciones posteriores y basales de ambos lóbulos inferiores. No se observan imágenes de condensación ni nódulos sospechosos. Han aparecido áreas de atenuación en vidrio esmerilado de distribución parcheada en ambos lóbulos superiores, con algunos nódulos centrolobulillares y septos engrosados, lo que puede estar en el contexto de congestión pulmonar. Corazón levemente aumentado de tamaño, con crecimiento de ambas aurículas, sin cambios. No se observa derrame pericárdico. Calcificación de la porción inferior del anillo valvular mitral. Calcificaciones coronarias. Grandes vasos mediastínicos de trayecto y calibre conservados. Ateromatosis cálcica aórtica y de vasos supra aórticos. Linfonodos mediastínicos paratraqueales izquierdos de hasta 8 mm, sin cambios. Nódulo tiroídeo izquierdo sin cambios. Secuela de fractura costal del arco posterior de la quinta costilla derecha. Costilla cervical derecha. Sonda enteral con extremo distal al antro gástrico.

Impresión:
Disminución del derrame pleural bilateral. Laminar a izquierda. Algunos signos de edema pulmonar. Resto del examen sin cambios significativos que consignar.